TC de tórax

Hallazgos:
Se logra adecuado contraste a nivel de arteria pulmonar y de sus ramas segmentarias. No se observan defectos de llene sugerentes de trombos. Arteria pulmonar a nivel de la bifurcación de calibre normal, mide 24 mm. Corazón de tamaño normal, con relación VD/VI menor a 1. Árbol tráqueo-bronquial principal permeable. Aorta torácica de calibre conservado y trayecto tortuoso, con placas parietales calcificadas en el arco y aorta descendente. Troncos supraaórticos elongados y con algunas placas cálcicas. No se identifican focos de condensación. Pequeño nódulo pulmonar de 4 mm en el segmento basal lateral derecho (imagen 191), inespecífico. Pequeña adenopatía en receso pericardiofrénico anterior de 7 mm de diámetro menor, inespecífica. El resto de los linfonodos mediastínicos son de tamaño normal. Superficie pleural y pericárdica sin alteraciones. Esqueleto torácico sin lesiones infiltrativas evidentes. Glándula tiroides aumentada de tamaño y de aspecto heterogéneo, con extensión hacia el mediastino superior.

Impresión:
Examen negativo para tromboembolismo pulmonar. Ateromatosis aórtica y de vasos supraaórticos Bocio, con extensión intratorácica.